Tomografía computada de tórax
Descripción de hallazgos: Árbol traqueo-bronquial principal permeable. Banda atelectásica basales bilaterales. Pulmones sin imágenes de condensación ni nódulos sospechosos. Superficies pleurales y pericardio sin alteraciones. Corazón de tamaño normal. Grandes vasos mediastínicos de trayecto y calibre normales. Ateromatosis en aorta descendente. No se observa linfonodos mediastínicos aumentados de tamaño. Esqueleto torácico sin lesiones traumáticas ni infiltrativas evidentes. Quiste cortical renal izquierdo 28 mm. Algunos divertículos de colon descendente, sin signos de complicación.
Impresión diagnóstica: Ateromatosis aórtica. Bandas atelectásicas subsegmentarias basales.